TC de tórax
Antecedentes clínicos: Cáncer de colon operado. Se compara con examen de marzo de 2018.
Hallazgos: Vía aérea principal permeable. No se observa focos de condensación. Nódulo pulmonar sólido en el lóbulo inferior derecho paracisural en el segmento superior, de 5 mm, sin cambios. No han aparecido otros nódulos. No se observa derrame pleural. Grandes vasos mediastínicos permeables y de calibre conservado. Corazón de tamaño normal. No se observa derrame pericárdico. Linfonodos mediastínicos de tamaño normal. Reservorio pectoral derecho, con extremo distal de catéter en vena cava superior. No se observa lesiones óseas destructivas.
Impresión: Nódulo pulmonar del lóbulo inferior derecho, estable.